Tomografía computada de tórax
Hallazgos: Vía aérea principal permeable. No se observa focos de condensación. Enfisema paraseptal bilateral leve. Opacidades reticulares bibasales y periféricas, asociado a algunas bronquiolectasias por tracción. Tenues opacidades en vidrio esmerilado peribroncovasculares en el lóbulo superior derecho. Pequeños nódulos pulmonares bilaterales de hasta 5 mm sin cambios y nódulo calcificado sugerente de broncocele en el lóbulo inferior derecho, también sin cambios. No se observa derrame pleural. Dilatación de aorta ascendente y aneurisma sacular del arco aórtico, sin cambios. Ateromatosis cálcica aórtica de arterias coronarias sin variaciones. Corazón levemente aumentado de tamaño, con crecimiento biauricular. Linfonodos mediastínicos de tamaño normal. Pequeña hernia hiatal por deslizamiento. Nódulo sólido de la región axilar derecha, sin cambios.
Impresión diagnóstica: Enfisema pulmonar asociado a enfermedad pulmonar intersticial, con algunos elementos de fibrosis. Focos en vidrio esmerilado pulmonares derechos, posiblemente de naturaleza inflamatoria. Resto del examen sin variaciones significativas.